Hallazgos:
Árbol traqueo-bronquial principal permeable. Traqueostomía bien posicionada. Secreciones a nivel de la tráquea y bronquio fuente derecho. Regresión significativa neumomediastino. Algunas burbujas aéreas aisladas en mediastino anterior. Artefactos de movimiento respiratorio. Opacidades en vidrio esmerilado en los lóbulos superiores. Ascenso del hemidiafragma derecho. Atelectasia basal posterior del lóbulo inferior derecho. No se observa derrame pleural. No se observa derrame pericárdico. Corazón de tamaño normal. Grandes vasos de trayecto y calibre normales. Linfonodo mediastínico prevascular de 10 mm. Sonda enteral avanzada en abdomen. Esqueleto torácico sin lesiones traumáticas ni destructivas.

Impresión:
Regresión significativa del neumomediastino. Opacidades en vidrio esmerilado en los lóbulos superiores, inespecífico, puede estar dado por hipoventilación. Adenopatía mediastínica prevascular, inespecífica.